Tomografía computada de tórax
Hallazgos: Vía aérea principal permeable. No se observa focos de condensación. Los nódulos pulmonares sólidos bilaterales se mantienen estables en número, tamaño y morfología, el mayor de 13 mm se ubica en el segmento basal posterior del lóbulo inferior derecho. No han aparecido nuevos nódulos. No se observa derrame pleural. Grandes vasos mediastínicos permeables y de calibre conservado. Placas de ateroma calcificadas en el arco aórtico, aorta descendente y origen de los troncos supraaórticos. Reservorio quimioterapia subcutánea pectoral derecho, con extremo distal de catéter en aurícula derecha. Corazón de tamaño normal. No se observa derrame pericárdico. Calcificaciones coronarias. Hernia hiatal por deslizamiento con ascenso del fondo gástrico al tórax, sin signos de complicación. Hernia de Bochdalek derecha con contenido adiposo, sin cambios. Pequeños nódulos hipodensos tiroideos bilaterales, estables. Esqueleto torácico sin lesiones óseas traumáticas ni infiltrativas evidentes.
Impresión: Estabilidad de los nódulos pulmonares bilaterales. Resto sin cambios significativos.